Hallazgos: Árbol tráqueo-bronquial principal permeable. Grandes vasos mediastínicos de trayecto y calibre normal. Cateter de quimioterapia subclavio izquierdo con extremo distal en aurícula derecha. Condensaciones y bandas atelectasicas bibasales. Leve derrame pleural bilateral. No se observa linfonodos mediastínicos aumentados de tamaño. Corazón de tamaño normal.
Impresión: Leve derrame pleural asociado a pequeñas condensaciones y bandas atelectasicas bibasales.